Informe de TC de tórax

Hallazgos:
Árbol traqueo-bronquial principal permeable. Nódulo de 13 mm en el segmento superior del lóbulo inferior derecho, asociado a un acúmulo de micronódulos adyacentes y vidrio esmerilado periférico. Linfonodos hiliares e interlobares derechos aumentados de tamaño hasta 10 mm. No se observan linfonodos mediastínicos aumentados de tamaño. Superficies pleurales y pericardio sin alteraciones. Corazón de tamaño normal. Grandes vasos mediastínicos de trayecto y calibre normales. Esqueleto torácico sin lesiones traumáticas ni infiltrativas evidentes. Imagen nodular parcialmente visualizada cervical derecha de hasta 16 mm, que puede corresponder a un linfonodo.

Impresión:
Nódulo en el segmento superior del lóbulo inferior derecho, asociado a vidrio esmerilado periférico y adenopatías ipsilaterales, que impresiona de origen inflamatorio. Considerar dentro del diagnóstico diferencial una tuberculosis.